DESCRIPCIÓN DE HALLAZGOS: Adecuada opacificación de la arteria pulmonar y sus ramas. No se observa defectos de llene sugerentes de trombos. Relación VD/VI menor a 1. Árbol tráqueo-bronquial principal permeable. Grandes vasos mediastínicos de calibre normal. Placas ateromatosas calcificadas en el arco aortico. Arteria subclavia derecha aberrante, que nace en arco aortico distal y cruza hacia la derecha por detrás del esófago. Pulmones bien insuflados, sin sombras de condensación. Escaso enfisema paraseptal en los lóbulos superiores. Nódulo de 5 mm de diámetro en el segmento lingular superior. No se observa derrame pleural. No se observa linfonodos mediastínicos aumentados de tamaño. Corazón de tamaño normal.
IMPRESIÓN DIAGNÓSTICA: Nodulo pulmonar de aspecto indeterminado. Ateromatosis calcica aortica. Enfisema pulmonar paraseptal. Arteria subclavia derecha aberrante.